Tomografía computada de tórax

Descripción de hallazgos:
Vía aérea principal permeable. No se observa focos de condensación. Nódulo cavitado en el segmento medial del LM (Imagen 160) de 6 mm de diámetro, sin cambios. Nódulo superior del LII (imagen 118) cavitado, sin variaciones. Opacidades nodulares basales del LID parcialmente definidas de 6 y 9 mm de diámetro que antes medían 3 y 6 mm respectivamente. Opacidad nodular basal lateral del LID (imagen 225) que también ha aumentado de tamaño (mide 8 mm versus 4 mm en estudio previo). Corazón de tamaño normal. Grandes vasos mediastínicos de trayecto y calibre normal. No se identifican adenopatías mediastínicas. Reservorio de quimioterapia en el tejido celular subcutáneo de la región pectoral derecha con extremo distal en la VCS.

Impresión:
Nódulos y opacidades nodulares pulmonares bilaterales persistentes, algunas de ellas de mayor tamaño.